Hallazgos:
Árbol traqueo-bronquial principal permeable. Pulmones sin imágenes de condensación ni nódulos sospechosos. Regresión de la opacidad en vidrio esmerilado en la base del lóbulo inferior izquierda. Banda atelectásica en língula. No se observa derrame pleural ni pericárdico. Corazón de tamaño normal. Grandes vasos mediastínicos de calibre y trayecto normal. No observan adenopatías mediastínicas aumentadas de tamaño. Persiste la adenopatía epipericárdica de 10 mm en el eje menor Esqueleto torácico sin lesiones óseas traumáticas ni infiltrativas.

Impresión:
Adenopatía epipericárdica sin cambios